Tomografía computada de tórax

Descripción de hallazgos:
Examen técnicamente limitado por condiciones de la paciente. Se logra adecuada opacificación del árbol arterial pulmonar hasta las ramas segmentarias. En este contexto no se observan defectos de llene compatibles con trombos de los segmentos evaluables. Tubo traqueal a 32 mm de la carina. Inmediatamente distal al tubo se observa una extensa perforación del aspecto posterolateral derecho de la tráquea que se extiende por aproximadamente 29 mm de la pared hasta el origen del bronquio fuente derecho. La colección aérea adyacente mide aproximadamente 38 mm de diámetro mayor. Se asocia severo neumotórax derecho colapso del LSD y lóbulo medio, mientras que el lóbulo inferior derecho se observa sólo parcialmente insuflado y con focos de condensación y áreas de vidrio esmerilado. Leve neumotórax derecho, con campo pulmonar mejor insuflado y presencia de opacidades en vidrio esmerilado difuso y algunas imágenes de consolidación periféricas y posteriores. Mediastino desviado a izquierda. Extenso neumomediastino en los 3 compartimientos, severo neumoperitoneo y enfisema de las partes blandas del tórax, abdomen y región cervical. Tubos de drenaje pleural, el derecho posicionado hacia el aspecto anterior y medial del hemitórax y el izquierdo en región apical. El tronco de la arteria pulmonar mide 23 mm. Cámaras cardiacas de tamaño conservado, con adecuada relación de las cámaras ventriculares. Pericardio sin lesiones. Aorta torácica sin cambios. Enfisema del intersticio peribroncovascular que margina algunas de los vasos pulmonares, de predominio central. Catéter venoso central izquierdo, con extremo distal en unión cavo atrial. Resto sin cambios.

Impresión diagnóstica:
Examen parcialmente limitado, negativo para tromboembolismo pulmonar. Extensa rotura de la pared póstero-lateral de la tráquea, asociado a severo neumotórax derecho con desviación del mediastino y colapso pulmonar. También se aprecia leve neumotórax derecho con extenso neumomediastino, neumoperitoneo y enfisema las partes blandas tóraco abdominales y cervicales. Neumonía multifocal, con hallazgos altamente sospechosos de neumonía COVID 19.